Tomografía computada de tórax

Descripción de hallazgos:
Vía aérea central permeable. Parénquima pulmonar adecuadamente insuflado, no se demostró nódulos sospechosos, condensación ni signos de enfermedad pulmonar intersticial. Superficies pleurales, pericardio sin alteraciones. En axila izquierda se aprecian adenopatías de hasta 20 mm. En relación a la cadena mamaria interna derecha se aprecia nódulo de 15 mm, sugerente de adenopatía, a nivel de cuarto espacio intercostal. Corazón de tamaño conservado. Grandes vasos mediastino de calibre y configuración normales. No se observan ganglios mediastínicos mayores de 10 mm.

Impresión:
Adenopatías axilar izquierda y mamaria interna derecha, de aspecto sospechoso.